TC de tórax

Descripción de hallazgos:
Árbol traqueo-bronquial principal permeable. Pulmones sin imágenes de condensación. Dos pequeños nódulos de 2 mm en los segmentos apical del lóbulo superior derecho y apicoposterior del lóbulo superior izquierdo. Superficies pleurales y pericardio sin alteraciones. Corazón de tamaño normal. Grandes vasos mediastínicos de trayecto y calibre normales. No se observa linfonodos mediastínicos aumentados de tamaño. Esqueleto torácico sin lesiones traumáticas ni destructivas. Presencia de tejido tímico en mediastino anterior, posiblemente por hiperplasia.

Impresión:
Pequeños nódulos pulmonares de naturaleza indeterminada.